Hallazgos: Traquea y bronquios principales permeables. Pequeño divertículo traqueal pósterolateral derecho Aorta y vasos supraaórticos de calibre conservado y permeables. Cavidades cardiacas sin alteraciones. No se observa derrame pericardico. Foco de condensación en el segmento anterior del lóbulo superior izquierdo asociado adenopatías prevasculares con centro necrotico de hasta 16 mm y otras en el espacio carotideo y paraaortico. No se observa otros focos de condensación No se observa derrame pleural ni neumotórax
Impresión diagnóstica: Los hallazgos descritos impresionan en el contexto de un proceso infeccioso en evolución. Se sugiere controlar con TC post tratamiento.